INFORME DE TC DE TÓRAX

HALLAZGOS:
Árbol traqueo-bronquial principal permeable. Pequeña dilatación tubular hacia el aspecto medial del origen del bronquio principal izquierdo, sin cambios. Pulmones sin imágenes de condensación ni nódulos sospechosos. No se identifican signos de enfermedad pulmonar intersticial difusa. Imágenes quísticas aéreas de pared imperceptible, subpleurales y algunas intraparenquimatosos de hasta 9 mm, que no han variado respecto a estudio previo. Superficies pleurales y pericardio sin alteraciones. Corazón de tamaño normal. Grandes vasos mediastínicos de trayecto y calibre normales. No se evidencian adenopatías hiliares, mediastínicas ni axilares. Esqueleto torácico sin lesiones traumáticas ni destructivas.

IMPRESIÓN:
Quistes aéreos bilaterales, sin cambios respecto a estudio previo. Considerar enfisema pulmonar en contexto de antecedentes de exposición. Resto del estudio sin hallazgos patológicos.